Antecedentes: 11+ dada pulmonar versus síndrome linfoproliferativo. Elevado. Traquea y bronquios permeables, de calibre conservado. Engrosamiento bronquial derecho, asimétrico con el lado contralateral, especialmente del lóbulo inferior, que es asociada a engrosamiento de septos interlobulillares de predominio basal. Derrame pleural derecho que se distribuye principalmente en la cisura mayor y menor y se asocia a engrosamiento pleural basal hacía anterior. No se observan focos de condensación. Quistes enfisematosos bilaterales de hasta 10.008 mm. Grandes vasos del mediastino de trayecto y calibre conservado. . Corazón aumentado de tamaño. Moderado derrame pericárdico. Adenopatías mediastínicas e hiliares bilaterales, de hasta 18 mm de diámetro.
Impresión: Cardiomegalia. Moderado derrame pericárdico. Engrosamiento intersticial asimétrico, lateralizado a derecha. Linfonodos hiliares y mediastínicos bilaterales aumentados de tamaño. Derrame pleural derecho loculado.